TC de tórax

Hallazgos:
Examen técnicamente limitado por artefacto de movimiento. Árbol traqueo-bronquial principal permeable. Pulmones poco insuflados. Opacidades bilaterales en vidrio esmerilado de distribución periférica y peribroncovasculares, mas evidentes en lobulos superiores, LM y lingula. Atelectasia-condensación en língula. Escasas bandas atelectásicas subpleurales en ambos lóbulos inferiores y en el lóbulo medio. Leve derrame pleural bilateral, mayor a derecha. Superficies pleurales y pericardio sin alteraciones. Corazón de tamaño aumentado. Grandes vasos mediastínicos de trayecto y calibre normales. Ateromatosis aórtica, coronaria y de troncos supra-aórticos. No se observan linfonodos mediastínicos aumentados de tamaño. Múltiples cambios de aspecto degenerativo multisegmentarios en los cuerpos vertebrales visibles, principalmente dorsales, con aumento de cifosis dorsal. Lesión osea expansiva del noveno arco costal posterior derecho.

Impresión:
Neumonía multifocal en patrón reportado como típico de COVID-19. Ateromatosis aórtica, coronaria y de troncos supra-aórticos. Leve derrame pleural bilateral, mayor a derecha. Lesión osea costal de naturaleza incierta.